TC de tórax

Hallazgos:
Árbol traqueobronquial principal permeable. Se observan múltiples bronquiectasias quísticas y varicosas comprometiendo todos los lóbulos. El compromiso es mayor en los lóbulos superiores. Estas bronquiectasias presentan paredes engrosadas. En varias zonas y particularmente en los lóbulos inferiores, se observan densidades en árbol en brote compatibles con impactación mucosa de la vía aérea pequeña. También se observa impactación mucosa de bronquios de mayor tamaño y algunas opacidades lobulillares rodeando estructuras bronquiales dilatadas, compatibles con focos neumónicos por colonización de la vía aérea. Ambos pulmones presentan además un patrón de atenuación en mosaico, compatible con bronquiolitis constrictiva. Grandes vasos mediastínicos y silueta cardiaca sin alteraciones. Se observan linfonodos mediastínicos aumentados de tamaño, principalmente subcarinales y en el hilio derecho. No se observa derrame pleural.

Impresión diagnóstica:
Hallazgos compatibles con fibrosis quística.